Tomografía computada de tórax
Hallazgos: Vía aérea principal permeable. No se observan focos de condensación. Nódulos pulmonares bilaterales, distribuidos al azar, algunos de ellos cavitados. Los de mayor tamaño se ubican en el segmento basal medial del LII de y en el segmento posterior del LSD y miden 28 y 15 mm de diámetro. Superficies pleurales y pericardio sin alteraciones. Corazón de tamaño normal. Grandes vasos mediastínicos de trayecto y calibre normal. El tronco de la arteria pulmonar mide 25 mm de diámetro. No se observa adenopatías mediastínicas. No se identifican lesiones óseas traumáticas ni destructivas.
Impresión: Nódulos pulmonares bilaterales compatibles con metástasis pulmonares de primario conocido.